INFORME DE TC DE TÓRAX

HALLAZGOS:
Árbol tráqueo-bronquial principal permeable. Grandes vasos mediastínicos de trayecto y calibre normal. Pulmones disminuidos de volumen. Patrón de densidades reticulares, asociado a bronquiectasias y bronquiolectasias por tracción, y panalización que presenta gradiente apico-basal. En el eje axial es de predominio periférico. Nódulo sólido en língula de 5 mm sin cambios respecto a examen anterior. No se observa derrame pleural. Linfonodos mediastínicos aumentados de tamaño. Corazón de tamaño normal. Aorta con calcificaciones parietales. Arterias coronarias con calcificaciones.

IMPRESIÓN:
Enfermedad pulmonar difusa con patrón UIP con leve progresión respecto a examen previo. Nódulo sólido de 5 mm en língula sin cambios respecto a examen anterior. Ateromatosis aórtica y coronario.